Descripción de hallazgos: Se obtiene contraste adecuado de la arteria pulmonar. Se observa abundantes artefactos de movimiento, los que limitan parcialmente la evaluación. No se observa defectos de llene sugerentes de trombo hasta ramas segmentarias. El árbol traqueo bronquial principal se observa permeable. No se observa focos de condensación. Fina banda atelectásica en el lóbulo medio y lóbulos inferiores. Derrame pleural laminar bilateral. Cámaras cardíacas dentro de rangos normales. Relación ventrículo derecho - ventrículo izquierdo menor a 1. El tronco de la arteria pulmonar mide 2.9 cm.
Impresión: Examen negativo para tromboembolismo pulmonar.